Informe de TC de tórax

Descripción de hallazgos:
Tráquea y bronquios permeables, de calibre conservado. Parénquiima pulmonar de estructura normal, sin focos de condensación ni nódulos sospechosos. No se observa derrame pleural. Grandes vasos del mediastino de trayecto y calibre conservado. Arterioesclerosis aórtica y de arterias coronarias. Corazón de tamaño normal. Pericardio sin alteraciones. Linfonodos hiliares y mediastínicos de tamaño normal. No se observan adenopatías supraclaviculares o axilares. Fractura por aplastamiento del cuerpo vertebral de T12 con leve desplazamiento del muro posterior. Nódulo tiroideo derecho de 10 mm.

Impresión:
Arterioesclerosis aórtica y coronaria. Aplastamiento parcial del cuerpo vertebral de T12. Nódulo tiroideo derecho.